HALLAZGOS:
Árbol traqueobronquial principal permeable, con algunas secreciones traqueales que se movilizan con la tos. Pulmones adecuadamente insuflados. Pequeños nódulos calcificados de 2 y 3 mm de diámetro en los segmentos derechos apical del lóbulo superior y basal lateral del lóbulo inferior, benignos, sin cambios. No han aparecido imágenes de condensación ni nódulos sospechosos. Superficie pleurales y pericárdicas sin alteraciones. Corazón de tamaño normal. Ateromatosis coronaria. Grandes vasos mediastínicos de calibre y trayecto conservados. Ateromatosis aórtica y de vasos supraaórticos. No se identifican linfonodos mediastínicos aumentados de tamaño. Hemangiomas de los cuerpos de T7 y T12 y de la escápula derecha, sin cambios. Secuela de fractura del aspecto anterior del segundo arco costal derecho. Hernias diafragmáticas posteriores bilaterales, con contenido adiposo, sin signos de complicación.

IMPRESIÓN:
Ateromatosis aórtica, coronaria y de vasos supraaórticos. El resto del estudio no presenta cambios de relevancia que mencionar.